Tomografía computada de tórax
Hallazgos: Árbol traqueo-bronquial principal permeable. Cambios post-quirúrgicos en pulmón derecho, con menor volumen de éste por segmentectomías, sin variaciones. Ha aparecido un pequeño nódulo sólido de 6 mm adyacente a material de sutura en el lóbulo inferior derecho (imagen 202, serie 2). Los restantes nódulos pulmonares y subpleurales bilaterales presentes en estudios previos no han variado en tamaño. Superficies pleurales y pericardio sin alteraciones. Corazón de tamaño normal. Grandes vasos del mediastino de calibre conservado. No se observa linfonodos mediastínicos aumentados de tamaño. Esqueleto torácico sin lesiones destructivas ni infiltrativas. Secuelas de fracturas costales a derecha. Nódulos sólidos mamarios derechos de hasta 10 mm, presentes en exámenes previos.
Impresión: Aparición de pequeño nódulo pulmonar en lóbulo inferior derecho. Restantes nódulos pulmonares bilaterales sin cambios respecto a examen previo.